TC de tórax

Hallazgos:
Tráquea y bronquios principales permeables. Parénquima pulmonar sin focos de condensación. Nódulo sólido de 13 mm en la língula (imagen 174), de contornos lobulados, con gruesa calcificación central. No se observa otros nódulos mayores de 4 mm. Pleura y pericardio sin alteraciones. Corazón de tamaño normal. Grandes vasos mediastínicos de calibre y trayecto normales. No se observa linfonodos mediastínicos ni hiliares mayores a 10 mm. Esqueleto sin lesiones óseas destructivas. Pequeña hernia de Bochdalek izquierda con contenido adiposo.

Impresión diagnóstica:
Nódulo pulmonar en la língula de aspecto no agresivo.